HALLAZGOS: Vía aérea central permeable. Opacidades de relleno alveolar mal delimitadas parcheadas en el campo pulmonar derecho, de predominio en lóbulo inferior, las que no han variado significativamente. Mínimo enfisema de predominio en lóbulos superiores. Adenopatía mediastínica subcarinal necrótica de 22 mm (imagen 145) sin cambios significativos. Engrosamiento mal delimitado con densidad de partes blandas en hilio pulmonar derecho, sin cambios. Corazón y grandes vasos de calibre y trayecto normal. Calcificación ateromatosa de la aorta y arterias coronarias. Corazón de tamaño normal. No hay derrame pleural ni pericárdico. No se demostró lesiones destructivas en el esqueleto torácico.
IMPRESIÓN: Opacidades mal delimitadas del campo pulmonar derecho y adenopatía mediastínica subcarinal, que permanecen estables, no observo nuevas lesiones torácicas. Ateromatosis aórtica y coronaria.